HALLAZGOS: Árbol traqueo-bronquial principal permeable. Pulmones adecuadamente insuflados, sin imágenes de condensación ni nódulos. En relación al ápice pulmonar izquierdo se visualiza estructura lineal con densidad metálica compatible con una sutura. Se observan pequeños engrosamientos focales pleurales bilaterales en relación al segmento superior de lóbulo inferior. Corazón de tamaño normal. Pericardio sin alteraciones. Grandes vasos mediastínicos de trayecto y calibre normales. El tronco de la arteria pulmonar mide 25 mm. No se observan linfonodos mediastínicos aumentados de tamaño. Esqueleto torácico sin lesiones. Incidentalmente se visualiza vesícula biliar con presencia de cálculo calcificado de 18 mm.
IMPRESIÓN: Cambios quirúrgicos apicales izquierdos. Colelitiasis.